Informe de TC de tórax
Hallazgos: Pulmones hipoinsuflados sin imágenes de condensación ni nódulos. Árbol traqueo bronquial principal permeable. No se observa derrame pleural. Bandas atelectásicas subsegmentarias bibasales. Corazón de tamaño normal. Grandes vasos mediastínicos de trayecto y calibre normal, permeables, tronco de la arteria pulmonar de 26 mm. Placa de ateroma calcificada a nivel del arco aórtico. Pequeña calcificación de 2 mm adyacente a nódulo tiroideo izquierdo. No se observan linfonodos mediastínicos aumentados de tamaño.
Impresión diagnóstica: Microcalcificación en relación a lóbulo tiroideo izquierdo.